Descripción de hallazgos:
Árbol tráqueo bronquial principal permeable. No observo focos de condensación. El nódulo sólido en el lóbulo inferior derecho de 5 mm, persiste de similares características (imagen 116). No observo engrosamiento ni derrame pleural. Vasos mediastínicos de trayecto y calibre normal. Leve ateromatosis calcificada aórtica. El esqueleto torácico no presenta lesiones óseas traumáticas ni destructivas.

Impresión:
Nódulo en el lóbulo inferior derecho sin cambios.